TC DE TÓRAX

HALLAZGOS:
Árbol traqueo-bronquial principal permeable. Escasas secreciones en la tráquea y bronquio fuente derecho. Nódulo en vidrio esmerilado de 6 mm en segmento ápico-posterior del LSI. Vidrio esmerilado subpleural y engrosamiento septal en el lóbulo medio, inespecífico, pudieran ser mínimos cambios fibróticos. Atelectasia en banda del lóbulo inferior izquierdo. Nódulo calcificado de 13 mm en segmento lingular inferior, benigno. Quiste aéreo de pared fina de 6 mm en el segmento anterior del lóbulo superior izquierdo. Superficies pleurales y pericardio sin alteraciones. Pequeña hernia diafragmática posterior derecha, sin signos de complicación. Ascenso del hemidiafragma izquierdo. Corazón marcadamente aumentado de tamaño, dependiente de cavidades auriculares, la AI con calcificaciones parietales. Implantes valvulares tricúspideo y mitral. Aorta y de trayecto calibre conservado. Placas calcificadas en arco y aorta ascendente. Gruesas calcificaciones en la confluencia de las venas braquiocefalicas y disminución de calibre de la vena yugular interna derecha, posiblemente secuelas de trombosis. Tronco de la arteria pulmonar mide 23 mm. Linfonodos mediastínicos e hiliares menores a 10 mm, algunos parcialmente calcificados. Pequeña hernia hiatal por deslizamiento. Esqueleto torácico sin lesiones de aspecto agresivo. Suturas metálicas de esternotomía indemnes. Calcificación pequeña mamaria izquierda.

IMPRESIÓN:
Nódulo subsólido de LSI de naturaleza indeterminada, se sugiere control en 6 a 12 meses. Cardiomegalia, con acentuada dilatación de las aurículas. Ateromatosis calcificada aórtica. Pequeña hernia hiatal.